HALLAZGOS:
Árbol traqueo - bronquial principal permeable. No se observa focos de condensación. En pulmón derecho se observa al menos 3 nódulos de aspecto sólido, de hasta 5,5 mm (imagen 83) ubicado en segmento posterior de LSD y uno de aspecto subsólido de 6,7 mm (imagen 48 mm) en el segmento apical de LSD. Otros pequeños nódulos bilaterales de hasta 3 mm. No se observa derrame pleural ni pericárdico. Corazón de tamaño normal. Grandes vasos mediastínicos de trayecto y calibre normales. Múltiples adenopatías cervicales inferiores derechas, una de ellas comprime vena yugular interna sin ocluirla totalmente. Adenopatías prevasculares, paratraqueales superiores derechas e inferiores bilaterales, hiliares derechas, subcarinales, paracardiacas derechas, mamarias internas izquierdas y axilares derechas., la de mayor de ellas de 24mm. Espondilosis dorsal incipiente. No se observa lesiones óseas traumáticas ni infiltrativas.

IMPRESIÓN DIAGNÓSTICA:
Múltiples adenopatías mediastínicas, axilares y cervicales, posiblemente en contexto de síndrome linfoproliferativo. Nódulo pulmonar subsólido derecho y nódulos pulmonares sólidos bilaterales, de naturaleza indeterminada.